Tomografía computada de tórax

Hallazgos:
Tráquea y bronquios principales permeables, de calibre y trayecto conservado. Grandes vasos mediastínicos de calibre y trayecto normales. En comparación a examen previo las adenopatías a nivel subcarinal, paratraqueal izquierda e hiliar derecha, impresionan disminuidas de tamaño, esta ultima de 11 mm de diámetro menor. Se identifica en segmento basal anterior derecho, masa irregular, la cual se observa de menor tamaño, mide 27 x 12 mm en sus ejes axiales mayores contactando minimamente la superficie pleural, nódulo satélite mide 13 x 0,6 mm. Nódulos espiculado apical derecho y lingular superior, ambos de 8 mm, sin variacion significativa en comparación a examen previo. Dos nódulos calcificados en segmento apico posterior del lobulo superior izquierdo de 7 mm, de aspecto cicatricial. Corazón de tamaño normal. No se observa derrame pericárdico. No se observa derrame pleural ni neumotórax.

Impresión diagnóstica:
Control de Ca de mama. Disminución de tamaño de la masa pulmonar del lobulo inferior derecha. Nódulos pulmonares bilaterales, sin cambios.